Tomografía computada de tórax
Antecedentes clínicos: Insuficiencia mitral severa. Cirugía de recambio valvular aórtico del 2004.
Hallazgos: Prótesis valvular aórtica y prótesis de aorta ascendente. Placas de ateroma en el cayado y aorta descendente. Corazón aumentado de tamaño a expensas principalmente de las cavidades izquierdas, particularmente la aurícula. Engrosamiento de las valvas de la mitral. No se observan trombos intracavitarios. La pared libre del VD se encuentra separada del cuerpo esternal por 5 mm. El tronco venoso braquiocefálico se encuentra separado del manubrio esternal por 4 mm. Circulación pulmonar conservada. El tronco de la arteria pulmonar mide 28 mm. Linfonodos mediastínicos e hiliares bilaterales aumentados de tamaño, de hasta 14 mm. También se observan linfonodos retrocrurales de mayor tamaño que lo habitual, hasta 6 mm Pequeña hernia hiatal por deslizamiento. Tráquea y bronquios permeables. Bronquiectasias quísticas en el segmento medial del lóbulo inferior derecho. Aumento atenuación en vidrio esmerilado bilateral de distribución parcheada, asociado a engrosamiento de las cisuras y leve de septos interlobulillares. Pequeños nódulos pulmonares bilaterales de hasta 5 mm. No se observa derrame pleural. Suturas metálicas esternales.
Impresión diagnóstica: Cardiomegalia. Signos de edema pulmonar intersticial. Adenopatías hiliares y mediastínicas , cuya naturaleza no puedo precisar, dado que se observan de mayor tamaño que lo esperable para una falla cardíaca. Bronquiectasias en el lóbulo inferior derecho. Pequeños nódulos pulmonares de naturaleza indeterminada.